INFORME DE TC DE TÓRAX
DESCRIPCIÓN DE HALLAZGOS: Árbol traqueo-bronquial principal permeable. Pulmones adecuadamente insuflados, no se observan focos de condensación. Opacidad sólida nodular de forma poligonal de 9 mm (imagen 157) en el segmento medio del LM, sin cambios con estudio previo. Múltiples pequeños nódulos pulmonares bilaterales, el mayor de ellos de hasta 5 mm, sin cambios respecto a estudio previo. No han aparecido nuevos nódulos pulmonares. Superficie pleural y pericárdica sin alteraciones. Corazón de tamaño normal. Grandes vasos mediastínicos de trayecto y calibre conservados. El tronco de la arteria pulmonar mide 27 mm. No se observan linfonodos mediastínicos aumentados de tamaño. Esqueleto óseo torácico sin lesiones de aspecto traumático o sustitutivo. Espondilosis dorsal.
IMPRESIÓN: Nódulos pulmonares bilaterales sin variaciones respecto al estudio previo.